Informe de TC de tórax
Descripción de hallazgos: Examen técnicamente adecuado, con buena opacificación de la arteria pulmonar y sus ramas. No se observan defectos de llene en el árbol arterial pulmonar compatibles con trombos. Tronco de la arteria pulmonar de 29 mm de diámetro. Cámaras cardiacas de tamaño conservado, con relación VD/VI < 1. Grandes vasos mediastínicos sin alteraciones. Ateromatosis calcica aortocoronaria. No se observan linfonodos mediastínicos aumentados de tamaño. Superficies pleurales y pericardio sin alteraciones. Árbol traqueo-bronquial principal permeable. Nodulo de 6 y 4 mm en el lóbulo medio. Nodulo de 5 mm en el segmento basal posterior del LII. Engrosamiento bronquial izquierdo, mas evidente hacia el LII, asociado a engrosamiento bronquiolar, atelectasias subsegmentarias y opacidades nodulares con morfología en arbol en brote. Esqueleto torácico sin lesiones traumáticas ni infiltrativas evidentes. En cortes de abdomen superior se observa un nodulo suprarrenal izquierdo de 14 mm y una imagen nodular renal izquierda de 30 mm.
Impresión diagnóstica: Examen sin evidencias de tromboembolismo pulmonar. Los hallazgos en relacion al lóbulo inferior izquierdo pueden estar en contexto de bronquiolitis infecciosa. Correlacionar con clinica y laboratorio. Leve dilatación del tronco de la arteria pulmonar. Ateromatosis calcica aortocoronaria. Nodulos pulmonares de naturaleza indeterminada. Nodulo suprarrenal izquierdo e imagen nodular renal izquierda no caracterizables en este estudio.